TC de tórax
Hallazgos: Examen con artefacto de movimiento respiratorio. Árbol traqueo-bronquial principal permeable. Traqueotomía a 50 mm de la carina ingresando por el aspecto posterolateral izquierdo de la tráquea cervical. Focos de condensación y atelectasia que comprometen los lóbulos inferiores, mayor en el izquierdo. Tenues opacidades en vidrio esmerilado bilaterales, asociado a engrosamiento septal interlobulillar. Leve derrame pleural bilateral, de similar cuantía que en examen previo. Pericardio sin alteraciones. Corazón aumentado de tamaño, principalmente a expensas de la aurícula izquierda. Ateromatosis de arterias coronarias. Grandes vasos mediastínicos de trayecto y calibre normales. Ateromatosis cálcica de aorta torácica. No se observa linfonodos mediastínicos aumentados de tamaño. Esqueleto torácico sin lesiones traumáticas ni infiltrativas evidentes. Catéter venoso central izquierdo con extremo distal en vena cava superior. Sonda enteral avanzada a abdomen. Lesión quística percutánea de la pared torácica posterolateral derecha, de aproximadamente 33 mm, sin cambios. Lóbulo tiroideo derecho aumentado de tamaño, nodular. Fractura consolidada del cuerpo del esternón. Fracturas del cuarto a sexto arcos costales anteriores izquierdos con leve impactación de los segmentos óseos, no presentes en examen previo.
Impresión diagnóstica: Focos de condensación bilaterales de aspecto inflamatorio- infeccioso. Leve derrame pleural bilateral. Algunos signos de edema pulmonar intersticial. Ateromatosis aortocoronaria. Fracturas costales recientes izquierdas.